TC de tórax

Hallazgos:
Árbol traqueo-bronquial principal permeable. Algunas secreciones mucosas en la tráquea. Pequeño foco de condensación atelectásico basal izquierdo. Áreas de retículo en zonas declive que puede estar dado por fenómenos hipoventilatorios. Nódulo sólido en el segmento apical del lóbulo superior derecho de 11 mm (imagen 73) y subpleural a nivel del segmento superior del lóbulo inferior derecho de 6 MM (imagen 141). Banda atelectásica basal derecha. Superficies pleurales y pericardio sin alteraciones. Corazón de tamaño normal. Grandes vasos mediastínicos de trayecto y calibre normales. No se observan linfonodos mediastínicos aumentados de tamaño. Espondilosis dorsal multisegmentaria.

Impresión:
Pequeño foco de condensación - atelectásico basal izquierdo. Nódulos pulmonares derechos, de naturaleza indeterminada, probablmente granulomas. Aumento de tamaño de cavidades cardicas